Hallazgos:
Examen técnicamente adecuado, con buena opacificación de la arteria pulmonar y sus ramas. No se identifica defectos de llenado en el árbol arterial pulmonar compatibles con trombos. La arteria pulmonar mide 21 mm de diámetro. Corazón de tamaño normal con relación VD/VI < 1, sin derrame pericárdico. Se han instalado catéteres venosos derechos, el yugular con extremo distal en la vena cava inferior y el subclavio con extremo distal en vena cava superior. Catéter central periférico izquierdo con extremo distal en vena axilar izquierda. No se observa adenopatías. Se ha desarrollado derrame pleural laminar izquierdo. Tráquea y bronquios principales permeables. Cánula de traqueostomía con extremo distal a 40 mm de la carina. Dilatación bronquial cilíndrica bibasal. Han disminuido en extensión y densidad de las opacidades en vidrio esmerilado bilaterales, especialmente en los lóbulos superiores, persistiendo leve engrosamiento septal asociado bibasal. Pequeños focos de condensación - atelectasia en los aspectos posteriores de los lóbulos inferiores. Banda de aspecto cicatricial apical derecha sin cambios. Estructura ósea sin lesiones de aspecto agresivo. Secuelas de fracturas costales izquierdas. Sonda enteral avanzada a estómago.

Impresión diagnóstica:
Sin evidencias de tromboembolismo pulmonar. Neumonía multifocal de menor extensión. Mínimo derrame pleural izquierdo. Resolución de las adenopatías mediastínicas. Resto del estudio sin cambios.